Informe de TC de tórax

Descripción de hallazgos:
Árbol traqueo-bronquial principal permeable. Destaca un compromiso difuso del parénquima pulmonar por vidrio esmerilado, con compromiso periférico, sin un claro gradiente; se observan algunas áreas de respeto parcheadas perihiliares, subpleurales y peri cisurales. Engrosamiento del intersticio peribroncovascular. Existen también áreas de engrosamiento de los septos interlobulillares Focos de condensación mal delimitados en ambos lóbulos inferiores. Bandas atelectásicas subsegmentarias bibasales. No se observa derrame pleural. Corazón aumentado de tamaño en forma leve. Pericardio sin alteraciones. Grandes vasos mediastínicos de trayecto y calibre normales. Linfonodos paratraqueales superiores bilaterales, prevasculares, para aórticos, paratraqueales inferiores derechos y subcarinales, los de mayor tamaño paratraqueales superiores a derecha, de hasta 21 mm. Esqueleto torácico sin lesiones traumáticas ni infiltrativas evidentes.

Impresión:
Los hallazgos descritos en el parénquima pulmonar son inespecíficos. Pueden estar en contexto de síndrome de distress respiratorio agudo, con o sin un cuadro inflamatorio-infeccioso subyacente. Linfonodos mediastínicos aumentados de tamaño, según lo descrito.